Tomografía computada de tórax

Hallazgos:
Se logra adecuado contraste a nivel de arteria pulmonar y ramas segmentarias. Se observan defectos de llene de ramas segmentarias de la arteria pulmonar del segmento apical del LSD, segmento superior del LID, segmentos basales lateral y posterior del LID, sugerentes de trombos. Defectos de llene de ramas segmentarias de la arteria pulmonar del segmento lingular y segmento basal posterior del LII, sugerentes de trombos. Arteria pulmonar a nivel de la bifurcación de calibre normal, mide 26mm. Cámaras cardiacas de tamaño normal, sin desviación de septo. Relación VD/VI menor a 1. Árbol tráqueo-bronquial principal permeable. Tubo endotraqueal con extremo distal a 3 cm de la carina. Grandes vasos mediastínicos de trayecto y calibre normal. Pulmones hipoinsuflados. Condensación atelectásica de ambos lóbulos inferiores, de predominio en LII. Opacidades difusas en vidrio esmerilado bilaterales, de predominio apical derecho. Leve derrame pleural bilateral mayor a izquierda. Adenopatía de 1,8 x 0,8 cm ubicada en la ventana aortopulmonar. Ateromatosis calcica del arco aórtico.

Impresión:
Tromboembolismo pulmonar multisegmentario sin signos de sobrecarga ventricular. Condensación atelectásica de ambos lóbulos inferiores, de predominio en LII. Leve derrame pleural bilateral mayor a izquierda.